Antecedentes clínicos de Ca ovárico en control. Se dispone de tomografía computada previa del 3 de septiembre del 2018 para comparar. Hallazgos. Tráquea y bronquios de calibre normal, permeables. No se han agregado lesiones nodulares ni áreas de condensación. Nódulo de 2mm estable en segmento posterior del lóbulo superior derecho. Persisten de linfonodos sub cisurales pulmonares derecho. Atelectasia subsegmentaria en lóbulo medio y lóbulo inferior derecho, sin cambios. No se ha agregado derrame pleural ni pericárdico. Corazón de tamaño normal. Arteria pulmonar de calibre observado. Aorta calibre y trayecto normales. Tronco vasculares supraaórticos de calibre normales. Catéter yugular derecho con extremo distal en vena cava superior. No se han agregado adenopatías en mediastino. Pared del tórax conservado. No se han agregado lesiones óseas destructivas.

Impresión:
Control Ca ovárico. Examen sin evidencias de diseminación al tórax. No hay variación significativa respecto del control tomográfico previo.